Hallazgos: Lesión sólida hiliar derecha con un realce heterogéneo y un área central hipodensa, que mide aproximadamente 64 x 64 mm en sus ejes mayores, extendiéndose hacia el mediastino ipsilateral con compromiso subcarinal, de la pared lateral derecha de la tráquea y de la carina alcanzando el nacimiento del bronquio fuente izquierdo. Además contacta la pared torácica anterior. La lesión infiltra el bronquio y rama de la arteria pulmonar para el lóbulo superior derecho, así como también la vena pulmonar superior derecha. La vena cava impresiona estar sólo contactada y comprimida por ésta. Resto de árbol tráqueo-bronquial principal permeable. Opacidad nodular focal en vidrio esmerilado en segmento apicoposterior de lóbulo superior izquierdo de 22 mm (imagen 102). Nódulos sólidos pulmonares en todos los lóbulos, el de mayor tamaño mide 6 mm en el lóbulo superior izquierdo. Un nódulo en vidrio esmerilado de 5 mm en la língula. Derrame pleural bilateral leve. Corazón de tamaño normal. Pericardio sin alteraciones. Grandes vasos mediastínicos de trayecto y calibre normal. Calcificaciones en aorta descendente. Adenopatías subcarinales de 11 mm. Lesiones líticas en cuerpos vertebrales de T5, T8, T9, T12 y T10 con aplastamiento de éste último e invasión del canal raquídeo por masa de partes blandas a este y compromiso de elementos posteriores de T10 y T11. También en arco posterior de 6ª costilla izquierda y glenoides izquierda.
Impresión: Masa neoplásica pulmonar hiliar derecha, que se extiende al mediastino ipsilateral y con compromiso broncovascular según lo descrito. Nódulos pulmonares sólidos en ambos pulmones, compatibles con implantes secundarios. Opacidad focal en vidrio esmerilado en lóbulo superior izquierdo, sospecha de lesión neoplásica. Leve derrame pleural bilateral. Adenopatías mediastínicas. Metástasis óseas múltiples, con colapso vertebral y compromiso del canal raquídeo a nivel de T10.